Informe de TC de tórax

Hallazgos:
Vía aérea principal permeable. Tubo endotraqueal con extremo distal de 30 mm de la carina. Extensas focos de condensación que comprometen los lóbulos inferiores mayor a izquierda, las regiones posteriores de lóbulos superiores, también mayor a izquierda y del segmento lateral del LM. Leve enfisema de predominio paraseptal bilateral. Derrame pleural laminar bilateral, discretamente mayor a izquierda. Grandes vasos mediastínicos de calibre conservado. Contenido hipodenso periférico y dilatación de las venas yugulares internas, mayor a izquierda. Placas de ateroma parietales aórticas, con algunas de aspecto vulnerable en el arco aórtico. Corazón con aumento de tamaño de las aurículas. Calcificaciones coronarias. Prótesis valvular mitral. No se observa derrame pericárdico. Tubo de drenaje pleural derecho con extremo distal en la región posterobasal y tubo pleural izquierdo con extremo distal en la región anterosuperior. Dos tubos de drenaje mediastínicos. No se observan colecciones mediastínicas. Mínima cantidad de gas en mediastino anterior, que impresiona en contexto postquirúrgico. Linfonodos mediastínicos menores de 10 mm. Sonda enteral avanzada abdomen. Electrodos epicárdicos. Alambres de esternotomía bien alineados. Mínimo enfisema de partes blandas preesternales. Catéter yugular derecho con extremo distal en vena cava superior.

Impresión:
Hallazgos compatibles con neumonía multifocal. Considerar aspiración. Derrame pleural laminar bilateral. Signos de trombosis venosa profunda yugular bilateral. Enfisema pulmonar. Ateromatosis aortocoronaria.